TC de tórax

Hallazgos:
Árbol traqueo-bronquial principal permeable. Persisten los pequeños focos de relleno alveolar con tenue vidrio esmerilado circundante apicales izquierdos, sin cambios significativos. No se observan nódulos sospechosos. Superficies pleurales sin alteraciones. Corazón de tamaño normal. No se observa derrame pericárdico. Tronco de la arteria pulmonar de calibre normal, mide 19 mm, con dilatación del aspecto proximal de ambas ramas de hasta 26 mm a izquierda. El resto de los grandes vasos mediastínicos de trayecto calibre normales. Calcificaciones parietales del arco aórtico como origen de la arteria subclavia izquierda y aorta descendente. Disminución de tamaño de las lesiones nodulares con densidad de partes blandas anterior en relación a la cadena mamaria interna izquierda: la ubicada a nivel del origen de los troncos supraaórticos, actualmente mide 27 x 29 mm en sus ejes axiales (29 x 33 mm en el previo), con reexpansión parcial del lumen del tronco braquiocefálico al que engloba, mientras que la ubicada a nivel la tercer y cuarta articulaciones costo esternales mide 36 x 12 mm (previamente 40 x 17 mm). No se observan adenopatías mediastínicas, hiliares ni axilares. Signos de mastectomía total izquierda. Reservorio quimioterapia subcutánea pectoral derecho con extremo distal en aurícula derecha. No se observan lesiones óseas traumáticas ni infiltrativas evidentes en el esqueleto torácico.

Impresión:
Focos de relleno alveolar asociados a opacidades en vidrio esmerilado apicales izquierdos sin cambios significativos, probablemente en contexto de daño pulmonar post actínico. Disminución de tamaño de las lesiones nodulares dependientes de la cadena mamaria interna izquierda, con reexpansión parcial del lumen del tronco braquiocefálico que engloba la más craneal. Resto del estudio sin cambios significativos.